Informe de TC de tórax

Hallazgos:
Traqueostomía con extremo distal a 66 mm de la carina. Enfisema de las partes blandas cervicales bajas y neumomediastino paratraqueal. Pulmones hipoinsuflados. En estas condiciones, no se identifican condensaciones. Pequeño nódulo yuxtacisural de aspecto sólido de 3,5 mm en el segmento superior del lóbulo inferior izquierdo (imagen 135). Enfisema paraseptal de predominio en lóbulos superiores con bulas de hasta 20 mm. Superficies pleurales sin engrosamientos o derrame. Grandes vasos de tamaño y trayecto conservado. Extensa ateromatosis aórtica y de vasos supraaórticos. Corazón de tamaño normal. Ateromatosis coronaria. Esófago de calibre y grosor conservado. Alteraciones degenerativas de columna dorso lumbar

Impresión:
Enfisema de partes blandas y neumomediastino en contexto post quirúrgico de instalación de traqueostomía. Pequeño nódulo en el lóbulo inferior izquierdo, inespecífico. Enfisema pulmonar. Ateromatosis aórtica, de vasos supraaórticos y coronaria.